Hallazgos:
Arteria pulmonar permeable y de calibre normal Se observa defecto endoluminal en rama arterial del segmento posterior del lobulo superior derecho Aorta permeable y de calibre normal Corazón de tamaño conservado sin derrame Campos pulmonares bien expandidos de transparencia conservada sin imágenes de condensación ni nódulos. Algunas pequeñas bulas enfisematosas en ambos lobulos superiores. No se observa derrame pleural. Adenopatias retroperitoneales y en el gastrohepático.

Impresión diagnóstica:
TEP segmentario postero superior derecho. Adenopatías retroperitoneales y en el gastrohepatico